Hallazgos:
Árbol tráqueo-bronquial principal permeable. Grandes vasos mediastínicos de trayecto y calibre normal. Pequeñas placas calcificadas en las paredes aorticas. Cateter de quimioterapia con su extremo distal en vena cava superior. Los pequeños nódulos pulmonares no presentan variaciones. No se observa derrame pleural. No se observa linfonodos mediastínicos aumentados de tamaño. Corazón de tamaño normal.

Impresión:
Pequeños nódulos pulmonares menores de 1 cm de diámetro estables en tamaño.